Informe de TC de tórax

Hallazgos:
Árbol traqueobronquial principal permeable. No se observa foco de condensación. No han aparecido nódulos pulmonares. Bandas atelectásicas subsegmentaria en el lóbulo medio y língula. No se observa derrame pleural. Corazón de tamaño normal. Superficie pericárdica sin alteraciones. Grandes vasos mediastínicos de trayecto y calibre conservados. No se observan linfonodos mediastínicos aumentados de tamaño. En el esqueleto torácico no se observan lesiones óseas destructivas.

Impresión:
Examen sin evidencia de diseminación torácica de primario conocido.